DESCRIPCIÓN DE HALLAZGOS: Examen con movimiento respiratorio. Se logra buena opacificación de la arteria pulmonar y sus ramas principales. No se observan defectos de llene en el árbol arterial pulmonar compatibles con trombos. Tronco de la arteria pulmonar de 29 mm de diámetro. Cámaras cardiacas de tamaño conservado, con relación VD/VI < 1. Grandes vasos mediastínicos de calibre y trayecto conservados. No se observan linfonodos mediastínicos aumentados de tamaño. Moderado a severo hidroneumotórax izquierdo, que dertermina atelectasia casi total del lóbulo inferior y parcial del lóbulo superior izquierdos. En fase no contrastada el líquido en cavidad pleural izquierda muestra densidad cercana a 0 UH, el cual tras el uso de contraste oral presenta aumento de su densidad (130 UH). Adyacente a la anastomosis esófago-gástrica se identifica una pequeña saliente de perfil del contraste hacia su aspecto postero lateral izquierdo, con aparente paso hacia el espacio pleural izquierdo. Derrame pleural laminar derecho, con atelectasias subsegmentarias basales derechas. Pericardio sin alteraciones significativas. Árbol traqueo-bronquial principal permeable. Pulmones sin imágenes de condensación. Esqueleto torácico sin lesiones infiltrativas evidentes. Cambios degenerativos en columna dorsal.
IMPRESIÓN DIAGNÓSTICA: Examen sin evidencias de tromboembolismo pulmonar. Hallazgos descritos sugieren la presencia de un posible trayecto fistuloso entero-pleural izquierdo. Moderado hidroneumotórax izquierdo, con atelectasia casi total del lóbulo inferior y parcial del lóbulo superior. Leve derrame pleural derecho.